TC de tórax
Hallazgos: Artefacto de movimiento respiratorio que dificulta la interpretación. Árbol tráqueo-bronquial principal permeable. Algunas dilataciones bronquiales cilíndricas bilaterales. No se observa focos de condensación ni nódulos de aspecto sospechoso. Pequeños nódulos calcificados derechos, benignos. Trazas de enfisemas centrolobulillar. Superficies pleurales y pericardio sin alteraciones. Corazón de tamaño normal. Grandes vasos mediastínicos de trayecto y calibre normales. Tronco de la arteria pulmonar de calibre normal. Placas parietales calcificadas en aorta y vasos supraaórticos. No se observa linfonodos mediastínicos aumentados de tamaño. Imágenes hipodensas en el 10º arco costal posterior derecho y otras más pequeñas en arcos costales posteriores izquierdos. No se observa fracturas.
Impresión diagnóstica: Ateromatosis aórtica y de vasos supraaórticos. Lesiones hipodensas costales bilaterales, inespecíficas. Bronquiectasias bilaterales.